TC de tórax
Descripción de hallazgos: Árbol traqueobronquial principal permeable. Patrón en mosaico probablemente debido a hipoinsuflación. Los nódulos pulmonares descritos en el segmento posterior del lóbulo superior derecho, cisural izquierdo y en el segmento superior del lóbulo inferior izquierdo, no presentan cambios. Atelectasias subsegmentarias por decúbito bilaterales. Atelectasias subsegmentarias en la língula, LM y segmento superior del LII. No se observa derrame pleural. Grandes vasos mediastínicos de trayecto y calibre normal. Ateromatosis cálcica de arco aórtico y válvula aórtica. Corazón de tamaño normal. No se aprecia derrame pericárdico. Mediastino anterior sin alteraciones, involución adiposa completa del timo. No se observa linfonodos mediastínicos aumentados de tamaño. Hernia hiatal por deslizamiento. Fijación cervical con placa y tornillos. Múltiples fracturas costales parcialmente consolidadas bilaterales. Espondilosis con acuñamiento anterior de algunos cuerpos vertebrales dorsales medios. Extensa atrofia muscular con transformación adiposa.
Impresión diagnóstica: Atelectasias subsegmentarias bilaterales. Nódulos pulmonares inespecíficos, sin cambios. Ateromatosis aórtica. Hernia hiatal por deslizamiento. Fracturas vertebrales dorsales con acuñamiento anterior. Fracturas costales parcialmente consolidadas.